Informe de TC de tórax
Hallazgos: Ascenso del hemidiafragma derecho. Vía aérea principal permeable. Tubo traqueal a 28 mm de la carina. Extensos focos de condensación que comprometen el lóbulo superior derecho y los lóbulos inferiores, y en menor medida, los lóbulos superior izquierdo y medio. No se observa derrame pleural. Grandes vasos mediastínicos de calibre conservado. Calcificaciones parietales aórticas. Corazón de tamaño conservado. No se observa derrame pericárdico. Linfonodos mediastínicos de tamaño normal. Sonda enteral avanzada a abdomen. Catéter yugular derecho con extremo distal en vena cava superior. Imagen ovalada bien delimitada con densidad de tejido adiposo en el espesor del músculo recto abdominal derecho, no visualizada completamente en los cortes superiores de abdomen. Esqueleto torácico sin lesiones destructivas.
Impresión: Hallazgos compatibles con neumonía multifocal. Ateromatosis aórtica. Lesión de estirpe lipomatosa en el músculo recto abdominal derecho.